Hallazgos:
Árbol traqueo-bronquial principal permeable. Pulmones adecuadamente insuflados, sin imágenes de condensación ni nódulos. No se identifica derrame pleural ni neumotórax. Corazón de tamaño normal, sin derrame pericárdico. Como variante anatómica se observa arteria subclavia derecha aberrante con curso retroesofágico. No se observan linfonodos mediastínicos ni axilares aumentados de tamaño. Esqueleto torácico sin lesiones infiltrativas. Fracturas parcialmente consolidadas de las costillas 9ª y 10ª derechas.

Impresión diagnóstica:
Examen sin hallazgos patológicos. Arteria subclavia derecha aberrante como variante anatómica.